Hallazgos: Árbol traqueo bronquial principal permeable. Cambios fibrosos en el pulmón derecho adyacente a la superficie pleural y de la pared sin cambios. A nivel del arco póstero lateral de la séptima costilla derecha existe una lesión osteolítica, asociada a una pequeña área de condensación pulmonar con bronquioloectasias por tracción y bronquiectasias a este nivel, que son de similares características que en estudio previo en cuanto a extensión y tamaño. Fracturas de la 5, 6 y 9ª costilla izquierda. Hay también una fractura de la 8va costilla con leve osteolisis posterior que no era evidente en examen previo. Patrón reticular periférico que estaba presente en estudio anterior y no presenta cambios. No se identifican otras áreas de condensación ni masas pulmonares. No hay derrame pleural ni neumotórax. Aorta torácica, tronco de arteria pulmonar y troncos arteriales supra aórticos de calibres conservados y permeables. Pequeñas calcificaciones a nivel del arco aórtico. Corazón de tamaño normal sin derrame pericárdico. No se observan adenopatías mediastínicas.
Impresión: Signos de enfermedad pulmonar intersticial sin patrón UIP (neumonia intersticial usual) y sin cambios al comparar con estudio previo. Lesión expansiva y lítica de la séptima costilla derecha, asociada a cambios fibrosos de origen actínico del parénquima pulmonar adyacente, de similares características que en estudio previo. Fracturas costales derechas. Ateromatosis cálcica aórtica.